Informe de TC de tórax
Hallazgos: Árbol traqueo-bronquial principal permeable. En el lumen de ambos bronquios principales se observan acúmulos de secreciones. Pulmones bien insuflados, no se observan imágenes de condensación. En el segmento apical del LSD se observan 3 nódulos calcificados de 9, 5 y 4 mm respectivamente. Pequeña bula subpleural apical derecha de 10 mm. Grandes vasos mediastínicos sin alteraciones. Corazón de tamaño normal. Pericardio sin alteraciones. Linfonodos mediastínicos de tamaño normal. Esqueleto torácico sin lesiones evidentes.
Impresión: Nódulos pulmonares apicales derechos calcificados,de aspecto benigno. Pequeña bula subpleural apical derecha.